Tomografía computada de tórax
Hallazgos: Adecuado contraste de la arteria pulmonar y sus ramas, no se identificaron defectos de llenado que sugieran trombos. Tronco de la arteria pulmonar de calibre normal. Corazón de tamaño normal, no se observa derrame pericárdico. Aorta torácica permeable y de calibre normal. No se identificaron adenopatías ni masas mediastínicas, tampoco derrame pleural. Vía aérea principal permeable. No se observa focos de condensación, de vidrio esmerilado ni nódulos pulmonares de aspecto sospechoso. Esqueleto torácico sin lesiones de carácter agresivo.
Impresión: Sin evidencias de tromboembolismo pulmonar.